Informe de TC de tórax

Hallazgos:
El nódulo de 3 mm, ubicado en el lóbulo inferior izquierdo, no presenta cambios de morfología ni tamaño. En el lóbulo medio se visualiza un nódulo de 3 mm y en el segmento anterior del lóbulo superior izquierdo un nódulo también de 3 mm, ambos sin variaciones al comparar con estudio anterior. No han aparecido otros nódulos. Superficies pleurales normales. Grandes vasos de configuración y calibre conservado. Ateromatosis aórtica. Corazón de tamaño normal. No se observan linfonodos hiliares o mediastínicos aumentados de tamaño. No se observan lesiones óseas. Cambios degenerativos de columna dorsal.

Impresión diagnóstica:
Ca de mama derecho operado. Control nódulos pulmonares sin cambios al comparar con estudio anterior.